HALLAZGOS:
Se logra adecuado contraste a nivel de arteria pulmonar y ramas segmentarias. Se observan defectos de llene subsegmentarios en las ramas basal posterior del LID y basal lateral del LII, sugerentes de trombos. Arteria pulmonar a nivel de la bifurcación de calibre normal. Cámaras cardiacas de tamaño normal, sin desviación de septo y con relación VD/VI menor a 1. Árbol tráqueo-bronquial principal permeable. Grandes vasos mediastínicos de trayecto y calibre normal. Ateromatosis cálcica aórtica. Pulmones bien insuflados, sin imágenes de condensación. Patrón de retículo intralobulillar, de aspecto inespecífico. Nódulo pulmonar en el segmento anterior del LSD, de 8 mm, con realce en anillo. No se observa derrame pleural. No se observa linfonodos mediastínicos aumentados de tamaño.

IMPRESIÓN:
Ttromboembolismo pulmonar subsegmentarios en las ramas basal posterior del LID y basal lateral del LII, sin signos de sobrecarga ventricular. Nódulo pulmonar en el segmento anterior del LSD, de características benignas. Patrón de retículo intralobulillar, de aspecto inespecífico.